Descripción de hallazgos: Tráquea y bronquios principales permeables. Han disminuido las opacidades en vidrio esmerilado peribroncovasculares bilaterales, persisten áreas en vidrio esmerilado periféricas mayor hacia la regiones posteriores de las bases pulmonares, de aspecto hipoventilatorio. Nódulos en vidrio esmerilado de 4 y 6 mm en segmento apicoposterior del lóbulo superior izquierdo (imagen 80 y 76) y de 7 mm en segmento superior del lóbulo inferior izquierdo (imagen 123). Pequeños nódulos sólidos pulmonares bilaterales de hasta 4 mm. Regresión de la atelectasia del lóbulo inferior izquierdo y del derrame pleural bilateral. Corazón de tamaño normal. No se observa derrame pericárdico. Grandes vasos mediastínicos de calibre y trayecto normales. Ateromatosis aórtica y coronaria y troncos supraaórticos. No se observa adenopatías mediastínicas. Esqueleto torácico sin lesiones traumáticas ni destructivas. Hernia hiatal por deslizamiento. Bocio tiroideo.
Impresión diagnóstica: Nódulos pulmonares bilaterales, de naturaleza indeterminada. Regresión de la atelectasia del lóbulo inferior izquierdo y derrame pleural bilateral. Ateromatosis aortocoronaria y troncos supraaórticos.